INFORME DE TC DE TÓRAX
DESCRIPCIÓN DE HALLAZGOS: Árbol tráqueo bronquial principal permeable. No se observan imágenes de condensación ni nódulos mayores de 4 mm. Bandas atelectásicas bibasales. Superficies pleurales y pericardio sin alteraciones. Corazón de tamaño normal. Grandes vasos mediastínicos de calibre y trayecto conservados. Tronco de la arteria pulmonar mide 25 mm. No se observan linfonodos aumentados de tamaño en el mediastino. Esqueleto torácico sin lesiones destructivas ni traumáticas. Pequeñas hernias diafragmáticas posteriores con contenido adiposo.
IMPRESIÓN DIAGNÓSTICA: Examen sin evidencias de diseminación torácica.